TOMOGRAFÍA COMPUTADA DE TÓRAX

HALLAZGOS:
Examen técnicamente adecuado, con buena opacificación de la arteria pulmonar y sus ramas. Se observan defectos de llene central en el árbol arterial pulmonar compatibles con trombos a nivel segmentario para el segmento medial del lóbulo medio, segmento superior del LII y língula inferior y otros defectos subsegmentarios para el segmento basal lateral del lóbulo medio, segmentos posteriores y basal anterior del LID y segmentos basales del LII. Tronco de la arteria pulmonar de 24 mm de diámetro. Cámaras cardiacas de tamaño conservado, con relación VD/VI < 1. Grandes vasos mediastínicos sin alteraciones. No se observan linfonodos mediastínicos aumentados de tamaño. Superficies pleurales y pericardio sin alteraciones. Árbol traqueo-bronquial principal permeable. Múltiples focos de vidrio esmerilado y condensaciones los primeros predominan en los lóbulos superiores, las segundas con predominio en lóbulos inferiores, y algunas de ellas asociadas a las áreas de compromiso arterial trombótico, sugerentes de infartos pulmonares. Esqueleto torácico sin lesiones de aspecto agresivo.

IMPRESIÓN:
Tromboembolismo pulmonar agudo bilateral segmentario y subsegmentario en las regiónes descritas, sin signos de sobrecarga derecha. Focos de condensación heterogénea bibasales sugerentes de infartos pulmonares. Hallazgos altamente de neumopatía COVID 19.